Descripción de hallazgos: El nacimiento de las arterias coronarias es normal. Dominancia derecha. Se observan múltiples placas ateromatosas calcificadas tanto en la arteria coronaria derecha e izquierda y en sus distintas ramas principales. Presentan un score de Agatston de 1658,2 UA. Parénquima pulmonar visible sin alteraciones.
Impresión: Score de calcio de 1658 UA, lo que se ha correlacionado con alto riesgo para eventos coronarios.